TOMOGRAFÍA COMPUTADA DE TÓRAX

HALLAZGOS:
Tráquea y bronquios principales permeables. Persiste el retículo periférico con bronquiectasias por tracción y panalización con gradiente apicobasal compatible con neumonía intersticial puntual, con signos de leve progresión de la fibrosis al comparar con estudio previo, caracterizado por mayor retículo y panalización. No se observa imágenes de condensación ni nódulos pulmonares de aspecto sospechoso. No se observa derrame pleural. Se mantiene el aumento de calibre del tronco de la arteria pulmonar, mide 34 mm, sin cambios. Placas ateromatosas calcificadas en la aorta y coronarias. Corazón de tamaño normal. Hipertrofia lipomatosa del septum interauricular, sin cambios No se observa linfonodos hiliares o mediastínicas mayores de 10 mm. Esqueleto toracico sin lesiones destructivas o infiltrativas. Incidentalmente se observa un quiste de abdominal adyacente al lóbulo hepático izquierdo, sin cambios de tamaño.

IMPRESIÓN DIAGNÓSTICA:
Control de enfermedad pulmonar intersticial compatible con UIP, y signos de leve progresión de la fibrosis. Aumento de calibre de la arteria pulmonar. Ateromatosis aórto- coronaria.